Hallazgos:
Árbol tráqueo-bronquial principal permeable. Grandes vasos mediastínicos de trayecto y calibre normal. Pulmones bien insuflados, sin imágenes de condensación. Nódulos pulmonares: Pulmón Derecho: LS: Segmento apical (2) de 2 y 4 mm. Segmento anterior (2) de 2 y 7 mm. LM: Segmento medial (2) 4 mm calcificado y de 7 mm. LI: Segmentos superior (3) de 3, 10 y 22 mm. Segmento basal lateral (4) de 2, 3, 4 y 5 mm. Pulmón Izquierdo: LI: Segmento singular superior (1) de 3 mm Segmento superior (1) de 2 mm subpleural. Segmento basal lateral (2) de 4 y 5 mm. Segmento basal posterior (4) tres de 5 mm y uno de 3 mm No se puede comparar el tamaño de los nódulos con estudio previo pues no se dispuso de las imágenes correspondientes. Áreas de opacidad en vidrio esmerilado en el segmento posterior del LID y el segmento medial del LMD. Bronquiectasias del LMD medial y lateral y del LID basal posterior. No se observa derrame pleural. Linfonodo calcificado paratraqueal inferior derecho y peribronquiales izquierdos. No se observan linfonodos mediastínicos aumentados de tamaño. Corazón de tamaño normal. Calcificaciones de la aorta ascendente.

Impresión diagnóstica:
Nódulo pulmonar del segmento superior de LID de aspecto neoplásico. Nódulos pulmonares bilaterales de aspecto indeterminado. Linfonodos mediastínicos calcificados